TC de tórax

Descripción de hallazgos:
Vía aérea principal permeable. Engrosamiento septal pulmonar bilateral asociado a escasas opacidades en vidrio esmerilado periféricas que predominan en los lóbulos superiores. No se observa signos de fibrosis pulmonar. Nódulos pulmonares bilaterales de entre 2 y 5 mm, el mayor en el segmento anteromedial del lóbulo inferior izquierdo. No se observa derrame pleural. Grandes vasos mediastínicos de trayecto y calibre normales. Corazón de tamaño normal. Crecimiento de la aurícula izquierda. Calcificaciones en arterias coronarias. Linfonodos mediastínicos menores de 10 mm. Esófago aumentado de calibre, con contenido líquido-aéreo. Calcificaciones hepáticas, la mayor de 7 mm.

Impresión diagnóstica:
Signos de edema intersticial pulmonar. Nódulos pulmonares bilaterales de naturaleza indeterminada. Ateromatosis cálcica de arterias coronarias. Dilatación esofágica.